Informe de TC de tórax

Hallazgos:
Árbol traqueo-bronquial principal permeable. Persisten las bronquiectasias en ambos lóbulos superiores y lóbulo medio, estas últimas en relación a atelectasia cicatricial segmentaria, sin cambios significativos. Persisten los focos de condensación periféricos en el lóbulo superior derecho, lóbulo medio y segmentos basales del lóbulo inferior derecho, en mayor medida que estudio previo. Ha disminuido la extensa condensación con componente atelectásico en el lóbulo inferior izquierdo, actualmente apreciando focos parcheados de condensación. Han aparecido focos de condensación en el lóbulo superior izquierdo. Se ha hecho evidente discreto engrosamiento septal liso de predominio en ambos lóbulos superiores. Derrame pleural bilateral laminar, de significativa menor cuantía que estudio previo. Grandes vasos mediastínicos de calibre normal. Adenopatías paratraqueales inferiores derechas de hasta 11 mm, no visible en estudio previo. Corazón de tamaño normal. Pericardio fino. Esqueleto torácico sin lesiones infiltrativas evidentes.

Impresión:
Múltiples focos de condensación bilaterales, compatible con neumonía multifocal. Adenopatías paratraqueales inferiores derechas, posiblemente reactivas. Bronquiectasias en los territorios descritos, sin cambios significativos.